HALLAZGOS: Tráquea y bronquios principales permeables. Múltiples lesiones quísticas en ambos campos pulmonares, de paredes finas y que no han variado respecto a estudio previo. Cicatriz por biopsia quirúrgica a nivel del lóbulo superior derecho. Nódulos pulmonares sólidos, uno de 12 mm en segmento basal medial del lóbulo inferior derecho y otro de 8 mm en segmento apical del lóbulo superior derecho, sin variaciones respecto a estudio previo. No se observa derrame pleural. No se observa neumotórax. Estructuras vasculares mediastínicas de calibre normal. Corazón de tamaño normal. No observo alteraciones pericárdicas. No observo adenopatías mediastínicas. Existe un engrosamiento difuso de carácter moderado de esófago, hallazgo que no estaba presente en el estudio previo.
IMPRESIÓN DIAGNÓSTICA: Secuelas de aspergilosis pulmonar, similares que en estudio previo. Dos nódulos pulmonares sólidos, sin variaciones significativas. Engrosamiento difuso de la pared esofágica, no presente en estudio previo ¿esofagitis?